Tomografía computada de tórax
Hallazgos: Tráquea y bronquios principales permeables. No se observan imágenes de condensación ni nódulos pulmonares sospechosos. No se observa derrame pleural. Corazón y tamaño normal. Pericardio sin alteraciones. Grandes vasos mediastínicos de calibre y trayecto normal. Mínima ateromatosis calcificada aórtica y coronaria. No se observan linfonodos mediastínicos mayores a 10 mm. Cambios degenerativos de la columna dorsal. No se observan lesiones óseas infiltrativas ni destructivas. Esteatosis hepática.
Impresión: Aterosclerosis aórtica y coronaria.